Tomografía computada de tórax
Descripción de hallazgos: Árbol traqueo-bronquial principal permeable. Pulmones adecuadamente insuflados, sin imágenes de condensación. Se identifican 8 pequeños nódulos de aspecto indeterminado, 2 en el LSI que miden 3 mm cada uno, 2 en el LII donde uno mide 3 mm y el otro 5 mm, 2 nódulos en el segmento lateral del lóbulo medio que miden 3 y 5 mm respectivamente y 2 en el LID que miden 5 y 10 mm, siendo éste último el de mayor tamaño. Superficies pleurales y pericardio sin alteraciones. Corazón de tamaño normal. Grandes vasos mediastínicos de trayecto y calibre normales. No se observan linfonodos mediastínicos aumentados de tamaño. Esqueleto torácico sin lesiones. En cortes abdominales se identifica aerobilia y un área irregular, de mayor densidad a nivel del fondo gástrico, que no realza en el estudio contrastado, que puede corresponder a sangre en decantación.
Impresión: Pequeños nódulos pulmonares de aspecto indeterminado, el de mayor tamaño ubicado en el segmento basal lateral del LID. Área de mayo densidad a nivel del fondo gástrico que puede corresponder a sangre en decantación. Aerobilia.